TC de tórax
Hallazgos: Arco aórtico de adecuado calibre, con sus ramas supraaórticas permeables. No se observa imagen de disección ni hematoma intramural. El tronco de la arteria pulmonar de hasta 24 mm de calibre, sin imágenes de trombo hasta sus ramas subsegmentarias. Cavidades cardiacas sin alteraciones. Parénquima pulmonar de adecuada densidad. Nódulo de 7 mm de diámetro en el segmento basal anteromedial del lobulo inferior izquierdo. No se observa derrame pleural ni neumotórax.
Impresión: Examen negativo para evento aórtico agudo. Nodulo pulmonar de naturaleza indeterminada en el lobulo inferior izquierdo.